Informe de TC de tórax

Hallazgos:
Árbol tráqueo-bronquial principal permeable. Pequeño nódulo cisural izquierdo con aspecto de linfonodo. No se observa nódulos pulmonares mayores de 4 mm. No se observa derrame pleural. Pericardio sin alteraciones. Corazón de tamaño normal. Grandes vasos mediastínicos de calibre y trayecto normal. No se observa linfonodos mediastínicos aumentados de tamaño. Esqueleto torácico sin lesiones destructivas ni infiltrativas evidentes.

Impresión diagnóstica:
Estudio sin hallazgos de significado patológico.